Tomografía computada de tórax

Hallazgos:
Artefacto de movimiento que limita evaluación del parénquima. Tubo endotraqueal a 9 mm de la carina, en posición baja. Bronquios principales permeables. Atelectasias segmentarias y subsegmentarias del segmento apical y posterior del lóbulo superior derecho, del segmento superior y segmentos basales del lóbulo inferior derechos También en el lóbulo inferior izquierdo, língula, segmento ápico posterior y en menor medida en segmento anterior. Corazón de tamaño normal. Pericardio sin alteraciones. No se observa neumotórax ni derrame pleural. No se aprecian linfonodos mediastínicos aumentados de tamaño. Esqueleto torácico visibles sin lesiones traumáticas ni destructivas evidentes.

Impresión diagnóstica:
Atelectasias segmentarias y subsegmentarias bilaterales. Tubo endotraqueal en posición baja.